Tomografía computada de tórax
Hallazgos: Colección pleural hidroaérea derecha, en el aspecto superior del hemitórax, que mide 39 x 76 x 95mm, que contiene un cuerpo extraño en el interior, compatible con material quirúrgico. Esta colección se extiende por fuera de la pared torácica entre las costillas 5ª y 6ª extendiéndose en forma laminar hacia el dorso, alcanzando un espesor de 13mm, con un aparente engrosamiento pleural derecho en relación a la colección. Cambios post quirúrgicos de neumonectomía del lóbulo superior derecho. Corchetes quirúrgicos en mediastino superior ipsilateral. Solución de continuidad en relación al 3 y 4 arco costal derechos, en línea media axilar, en relación a colección descrita. Árbol traqueo bronquial principal izquierdo permeable. Existe aparente comunicación del árbol bronquial derecho con la colección descrita. A derecha existe un engrosamiento parietal bronquial difuso, más notorio de la bifurcación del lóbulo inferior y medio, con disminución de calibre en el tercio proximal del bronquio para el lóbulo medio. El lóbulo medio se encuentra parcialmente atelectásico, principalmente en el segmento lateral. Imágenes nodulillares centrolobulillares y patrón de árbol en brote en el lóbulo inferior derecho. Foco de relleno alveolar en segmento anterior del lóbulo inferior derecho. Leve engrosamiento septal interlobulillar liso en el lóbulo medio e inferior. A izquierda no se observan focos de condensación ni nódulos de aspecto sospechoso. A derecha no se observan nódulos mayores de 4 mm. Moderado enfisema centro - lobulillar y paraseptal bilateral. No se observa derrame pleural. Leve cantidad de derrame pericárdico. Cámaras cardíacas de tamaño normal. Grandes vasos mediastínicos de calibre normal. Placas ateromatosas cálcicas aórticas y coronarias. Adenopatías mediastínicas paratraqueales, paraesofágicas, paraaórticas y subaórticas de hasta 11 mm. Imagen lítica en el cuerpo vertebral C6 con características de hemangioma.
Impresión diagnóstica: Antecedente de lobectomia superior derecha. Colección pleural superior derecha con contenido hidroaéreo, y extensión extratorácica en relación a cambios post quirúrgicos. Aparente comunicación con el árbol bronquial derecho. Imágenes nodulares centrolobulillares y patrón de árbol en brote asociado a engrosamiento de paredes bronquiales. Considerar aspiración versus proceso inflamatorio-infeccioso. Aparente engrosamiento pleural derecho en relación a la colección. Recidiva? Moderado enfisema centro - lobulillar y paraseptal bilateral. Adenopatías mediastínicas. Ateromatosis aórtica y coronaria.